Informe de TC de tórax

Hallazgos:
Árbol traqueo-bronquial principal permeable. Persiste el engrosamiento difuso de la pared bronquial, sin cambios. Aumento significativo de tamaño de los nódulos pulmonares conocidos. A modo de ejemplo del nódulo cavitado en el lóbulo medio (imagen 195), actualmente mide 25 mm y antes 13 mm, el nódulo lingular actualmente con centro hipodenso, de bordes espiculados y que contacta el pericardio mide 26 mm y previamente medía 8 mm (imagen 176) y el nódulo subpleural del segmento basal lateral del LII (imagen 230) mide 10 mm y previamente 4 mm. También ha aparecido pequeño nódulo con cavitación central de 6 mm en segmento superior del lóbulo inferior izquierdo y se ha hecho evidente un nódulo de 8 mm en el segmento anterior del lóbulo inferior derecho (imagen 237) No se observa focos de condensación. Superficies pleurales sin alteraciones. No se observa derrame pericárdico. Corazón de tamaño normal. Grandes vasos mediastínicos permeables y de calibre normal. Catéter venoso derecho con extremo distal en vena cava superior. Adenopatía hiliar izquierda de 10 mm. Pequeña hernia hiatal por deslizamiento. No se observa lesiones óseas destructivas evidentes en el esqueleto torácico. Nódulos tiroideos hipodensos bilaterales, sin cambios.

Impresión:
Aumento de tamaño de los nódulos pulmonares conocidos y aparición de nuevos nódulos, con el aspecto de metástasis de primario conocido. Adenopatía hiliar izquierda.